TC de tórax

Hallazgos:
Tráquea y bronquios principales permeables. Extensa cavitación en lóbulo superior izquierdo que contacta la superficie pleural y mide aproximadamente 73mm x 53 mm en sus ejes axiales máximos. Se asocia a otra imagen cavitada más pequeña de 25 mm hacia su aspecto inferior, está última comunicada a un bronquio segmentario. En control actual presenta disminución significativa del espesor de sus paredes, no identificando engrosamientos nodulares. También se han resuelto el nivel líquido en su interior así como la mayoría de las densidades micronodulares centrolobulillares satélites y las ubicadas en la língula, solo persistiendo escasos micronódulos en el segmento basal posterior del lóbulo inferior izquierdo, posiblemente residuales. Ya no se observa neumotórax izquierdo. No se identifica derrame pleural ni pericárdico. Grandes vasos mediastínicos de calibre conservado. Corazón de tamaño normal. No se aprecian adenopatías mediastínicas. Pequeño linfonodo calcificado axilar izquierdo. Leve dilatación del esófago, con contenido aéreo y sonda enteral cursando por esófago torácico con extremo distal infradiafragmático. Esqueleto torácico sin lesiones traumáticas o destructivas evidentes.

Impresión:
Extensa cavitación en el lóbulo superior izquierdo, con una cavitación más pequeña y caudal que se encuentra comunicada a un bronquio segmentario. Se han resuelto significativamente los signos de bronquiolitis infecciosa, el neumotórax izquierdo y el contenido líquido intra cavitario. Resto sin cambios significativos.